Tomografía computada de tórax

Descripción de hallazgos:
Vía aérea central permeable. Escasas secreciones traqueales. Dilataciones bronquiales de predominio en LSD y LII. Opacidades en vidrio esmerilado parcheadas de distribución predominantemente periféricas en todos los segmentos pulmonares, mayor en LSD e inferiores. Se asocian a focos de condensación también de predominio periféricos que determinan disminución de volumen y dilataciones bronquiales en LSD y LII. Bandas fibrocicatriciales en ápex izquierdo. Nódulo sólido de márgenes espiculados de 8 mm (previo 6 mm) en el segmento apical del LSD (imagen 108), de mayor tamaño y marginado por quistes aéreos multitabicados de aspecto enfisematoso, en un área de 26 mm no visible previamente. Trazas de enfisema centroacinar. Superficies pleurales sin alteraciones. Corazón de tamaño normal. Calcificaciones coronarias. Leve derrame pericárdico. Tronco de la arteria pulmonar mide 28 mm. Grandes vasos eleongados, de calibre normal. Placas de ateroma cálcicas en la pared del arco, aorta descendente y troncos supraaórticos. Lipoma paracavo como variante. No se observa adenopatías mediastínicas. Hernia hiatal. No se observa lesiones óseas de aspecto agresivo. Marcados cambios degenerativos de la columna vertebral con esclerosis de las plataformas.

Impresión diagnóstica:
Hallazgos pulmonares altamente sugerentes de neumonía por COVID-19. Nódulo sólido en LSD de mayor tamaño, de aspecto altamente sospechoso, marginado por espacios quísticos multitabicados ¿crecimiento lepídico?. Se sugiere biopsiar o complementar con PET/CT una vez resuelto cuadro actual. Leve enfisema pulmonar. Leve derrame pericárdico. Ateromatosis aortocoronaria y de troncos supraaórticos. Hernia hiatal.